TC DE TÓRAX
HALLAZGOS: Se obtiene adecuada opacificación tronco arterial pulmonar y de sus ramas principales, no identificando imágenes endoluminales sugerentes de trombosis en segmentos evaluables. Artefacto de movimiento hacia las ramas subsegmentarias de ambos lóbulos inferiores. Diámetro del tronco pulmonar de 26 mm. Corazón de tamaño normal, con adecuada relación VD/VI. Aorta permeable, de calibre conservado, con algunas placas de ateroma mixtas, sin estenosis significativa. Han aparecido focos de condensación en el aspecto posterior de ambos lóbulos inferiores y pequeñas opacidades focales de vidrio esmerilado en el lóbulo superior derecho. No se identifica derrame pleural ni pericárdico. Catéter venoso central yugular derecho con extremo distal en vena cava superior. Sonda enteral con extremo distal en cuerpo gástrico. No se observan linfonodos mediastínicos, hiliares ni axilares aumentado de tamaño. No se identifican lesiones óseas traumáticas ni infiltrativas. Glándula tiroides aumentada de tamaño a expensas de un gran nódulo de 4 cm del lóbulo derecho, que se insinúa hacia el mediastino superior, sin cambios.
IMPRESIÓN: Examen sin signos de trombo embolismo pulmonar. Han aparecido focos de condensación bibasales y otros pequeños focos en vidrio esmerilado en lóbulo superior derecho de aspecto inflamatorio-infeccioso. Resto sin cambios.